HALLAZGOS: Tráquea y bronquios principales de calibre conservado y permeables. Parénquima pulmonar de estructura normal, sin focos de condensación. Nódulo pulmonar de 2 mm. en el segmento basal anterior del lóbulo inferior derecho, sin cambios respecto a examen previo. No se observa derrame pleural. Grandes vasos mediastínicos de trayecto y calibre normal. Corazón de tamaño normal. Pericardio sin alteraciones. Aorta con placas de ateroma calcificadas en su pared. Linfonodos mediastínicos e hiliares normales. Esqueleto torácico sin alteraciones. Nódulo tiroídeo izquierdo de 22 mm. sin cambios respecto a examen previo.
IMPRESIÓN DIAGNÓSTICA: Nódulo tiroídeo izquierdo sin cambios respecto a examen previo. Nódulo pulmonar de naturaleza indeterminada, estable en tamaño. Ateromatosis aórtica.